Tomografía computada de tórax

Descripción de hallazgos:
Tráquea y bronquios fuentes permeables. Engrosamiento bilateral de las paredes bronquiales, especialmente en los lóbulos inferiores. Contenido hipodenso en bronquios segmentarios y subsegmentarios de los lóbulos inferiores. Fenómenos atelectásicos en segmentos basales de los lóbulos inferiores. Extenso enfisema centrolobulillar y paraseptal bilateral. Pequeños nódulos pulmonares derechos menores de 4 mm. Derrame pleural leve a derecha y laminar a izquierda. Pequeño foco de engrosamiento pleural apical izquierdo. Grandes vasos mediastínicos de trayecto conservado, con extensas calcificaciones parietales aórticas y en troncos supraaórticos. Tronco de la arteria pulmonar de 29 mm. Corazón de tamaño conservado, con extensas calcificaciones en arterias coronarias. Linfonodos mediastínicos paratraqueales inferiores izquierdos de hasta 12 mm. Linfonodos periesofágicos de hasta 5 mm. Nódulo hipodenso tiroídeo izquierdo de 19 mm. Lesión focal hepática derecha hipodensa de 5 mm, posiblemente quiste.

Impresión:
Enfisema pulmonar severo. Atelectasia parcial de los lóbulos inferiores asociada a signos de obstrucción bronquial, posiblemente por secreciones. Pequeños nódulos pulmonares derechos de naturaleza indeterminada. Ateromatosis cálcica aórtica, de troncos supraaórticos y arterias coronarias. Leve derrame pleural bilateral. Linfonodos mediastínicos levemente aumentados de tamaño.